HALLAZGOS:
El árbol traqueo bronquial principal se observa permeable. Nódulo de 2,6 mm. de diámetro en el segmento apical del lóbulo superior derecho. Nódulo de 3 mm. de diámetro en el segmento lingular inferior. Nódulo de 2,4 mm. de diámetro en el segmento basal lateral del lóbulo inferior izquierdo. Nódulo de 1,8 mm. de diámetro en el segmento basal lateral del lóbulo inferior izquierdo. No se observa derrame pleural ni focos de condensación. Pequeño quiste pulmonar con contenido aereo en el segmento lateral del lóbulo medio, de 11 mm de diámetro. Placas calcificadas en las paredes aórticas. Dilatación del tronco de la arteria pulmonar que alcanza 35 mm. de diámetro. Cámaras cardiacas de tamaño dentro de rangos normales. Discreto engrosamiento pericárdico.

IMPRESIÓN:
Pequeños nódulos pulmonares de naturaleza indeterminada. Dilatación del tronco de la arteria pulmonar ¿hipertensión pulmonar?.